Informe de TC de tórax

Hallazgos:
Árbol traqueo-bronquial principal permeable. Tenues opacidades parchadas en vidrio esmerilado bilaterales, predominantemente peribroncovasculares, que comprometen todo los lóbulos pulmonares y se asocian a bandas parenquimatosas, algunas de distribución arciforme mayor en lóbulos inferiores. Se asocian a leve retracción de las cisuras y dilataciones bronquiolares. Leve enfisema paraseptal apical derecho. No se observan nódulos sospechosos. Nódulo calcificado en el lóbulo inferior izquierdo de 7 mm, benigno. No se identifica derrame pleural ni pericardico. Corazón de tamaño normal. Ateromatosis coronaria. Grandes vasos mediastinicos de calibre conservado. No se observan linfonodos mediastinicos aumentados de tamaño. Esqueleto torácico sin lesiones óseas de aspecto agresivo. Leves cambios degenerativos en la columna dorsal. Secuela de fractura del cuarto arco costal anterior izquierdo.

Impresión:
Hallazgos pulmonares sugerentes de la etapa fibroproliferativa tardía del síndrome de distress respiratorio, con persistencia de opacidades en vidrio esmerilado bilaterales, que pudiesen ser aún parcialmente reversibles. Se sugiere control alejado con este mismo método. Leve enfisema paraseptal. Ateromatosis coronaria.